TC de tórax
Hallazgos: Árbol tráqueo-bronquial principal permeable. Defectos de llenado endoluminal segmentario de las ramas de las arterias pulmonares, a nivel basal lateral y posterior derecho y basal posterior izquierdo, compatibles con trombos. Tronco de arteria pulmonar mide 2,2 cm. Cardiomegalia leve, sin desviación del septo interventricular a izquierda; relación VD/VI es mayor a 1 No hay derrame pericárdico. Grandes vasos mediastínicos y supraaórticos permeables, de trayecto y calibre normal. Imagen de condensación en segmento basal posterior del lóbulo izquierdo. No se observa linfonodos mediastínicos aumentados de tamaño. No se observa derrame pleural ni neumotorax.
Impresión: Tromboembolismo pulmonar periférico bilateral, que compromete ramas segmentarias basal lateral derecho y basal posterior izquierdo. Ssignos de sobrecarga ventricular derecha Condensación basal posterior izquierda